Informe de TC de tórax

Hallazgos:
Árbol tráqueo-bronquial principal permeable. Divertículo traqueal posterolateral derecho. No se observa focos de condensación. Nódulos sólidos pulmonares en los lóbulos superior derecho, medio e inferior izquierdo, similares en tamaño en cuanto a estudio previo. El mayor de ellos mide 5 mm ubicado en el segmento lateral del lóbulo medio (imagen 155). Pequeños nódulos en vidrio esmerilado descritos previamente, estables en tamaño. No han aparecido nuevos nódulos. Pleura sin alteraciones. Corazón de tamaño normal. Pericardio sin alteraciones. Grandes vasos mediastínicos de trayecto y calibre normal. No se observa linfonodos mediastínicos aumentados de tamaño. Esqueleto óseo sin lesiones infiltrativas. Pequeña hernia hiatal por deslizamiento.

Impresión:
Nódulos pulmonares bilaterales sin cambios respecto a estudio previo. Pequeña hernia hiatal.